Informe de TC de tórax

Hallazgos:
Vía aérea principal permeable. No se observa focos de condensación ni nódulos pulmonares sospechosos. Tres pequeños nódulos pulmonares de 3 mm de los segmentos apical de lóbulo superior derecho (imagen 37), basal anterior del lóbulo inferior derecho (imagen 115) y basal lateral del lóbulo inferior izquierdo (imagen 135). No se observa derrame pleural. Grandes vasos mediastínicos permeables y de calibre normal. Corazón de tamaño normal. No se observa linfonodos mediastínicos aumentados de tamaño. No se observa adenopatías hiliares ni axilares. Pequeño nódulo suprarrenal derecho de 10 mm. Esqueleto torácico sin lesiones destructivas.

Impresión diagnóstica:
Pequeños nódulos pulmonares bilaterales de naturaleza indeterminada. Pequeño nódulo suprarrenal derecho.